Descripción de hallazgos:
Examen técnicamente adecuado, con buena opacificación de la arteria pulmonar y sus ramas. No se observan defectos de llene en las ramas de la arteria pulmonar compatibles con trombos. Tronco de la arteria pulmonar de 27 mm de diámetro. Corazón de tamaño aumentado, con relación VD/VI < 1. Ateromatosis coronaria. Grandes vasos mediastínicos de trayecto conservado. No se observan linfonodos mediastínicos aumentados de tamaño. Superficies pleurales y pericardio sin alteraciones. Tráquea y bronquios principales permeables. Artefacto de movimiento que limita evaluación del parénquima pulmonar, bajo estas condiciones no se aprecia imagen de condensación ni nódulos sospechosos. Opacidades subpleurales reticulares bilaterales de predominio basal con algunas áreas de vidrio esmerilado basales, posiblemente debido a fenómeno hipoventilatorio. Esqueleto torácico sin lesiones traumáticas ni de aspecto agresivo evidentes. Hernia hiatal. De forma incidental se aprecia imagen hepática sugerente de aerobilia.

Impresión:
Examen sin evidencia de tromboembolismo pulmonar.